TC DE TÓRAX

DESCRIPCIÓN DE HALLAZGOS:
Árbol traqueo-bronquial principal permeable. Parénquima pulmonar sin imágenes de condensación. Persiste nódulo apical derecho de 5 mm., sin cambios significativos. No han aparecido nuevos nódulos. Cambios postquirúrgicos del LII, sin cambios. Corazón de tamaño normal. No se observa derrame pericárdico. Grandes vasos mediastínicos de trayecto y calibre normales No se observan linfonodos mediastínicos aumentados de tamaño. No se observa derrame pleural. Esqueleto torácico sin lesiones óseas destructivas. Reservorio de quimioterapia en pared torácica superior izquierda con extremo distal de catéter en vena cava superior.

IMPRESIÓN:
Nódulo apical derecho sin cambios.